Hallazgos:
Arbol traqueo bronquial principal permeable. En el esófago proximal, a nivel extratorácico, se observa un destaca un engrosamiento, circunferencial estenosante, de contornos parcialmente delimitados, que invade las partes blandas adyacentes y la pared posterior traqueal, condicionando un área de disminución del lumen de la vía aérea adyacente por impronta de esta. No se observa un claro plano de clivaje a este nivel. La lesión también se observa una glándula tiroidea, con signos de compromiso del LTI. Asociado a esta lesión se observan adenopatías supraclaviculares y de las cadenas yugulares bilaterales, la de mayor tamaño en el grupo II, que presenta un centro necrótico y mide 17 mm. Cambios cicatriciales bilaterales que predominan en lóbulos superiores con granuloma calcificados de hasta 17 mm de diámetro, asociado a distorsión y dilatación de la vía aérea adyacente y patrón en mosaico de perfusión bilateral, principalmente a derecha, que se intensifica en el estudio espirativo. No se observan focos de condensación. Atelectasia subsegmentaria basal derecha. Superficies pleurales y pericardio sin alteraciones. Grandes vasos mediastínicos de calibre y trayecto conservado. Arteria pulmonar mide 27 mm en su origen. No se observan linfonodos mayores a 10 mm en el mediastino. Ganglios linfáticos paraaórticos de hasta 5 mm. y en la ventana aortopulmonar de hasta 9 mm Esqueleto torácico sin lesiones traumáticas ni destructivas evidentes.

Impresión diagnóstica:
Engrosamiento parietal concéntrico de aspecto neoplásico del esófago proximal, con invasión de la glándula tiroides y amplio contacto con la pared posterior traqueal. Adenopatías supraclaviculares y cervicales de aspecto secundario. Cambios cicatriciales pulmonares bilaterales, con mayor probabilidad secundarios a TBC. Signos de bronquiolitis constrictiva.